Descripción de hallazgos: Examen técnicamente adecuado, con buena opacificación de la arteria pulmonar y sus ramas. No se observa defectos de llene en el árbol arterial pulmonar compatibles con trombos. Particularmente, las ramas subsegmentarias en relación al foco en control están permeables y de calibre conservado. Árbol traqueo-bronquial principal permeable, con leve engrosamiento bronquial e impactaciones mucosas en la vía aérea distal del lóbulo inferior izquierdo. Persiste el foco de condensación mal delimitado periférico que compromete principalmente el segmento basal lateral del lóbulo inferior izquierdo, de mayor tamaño en examen previo, en su porción más caudal presenta una morfología perilobulillar. Otras densidades centrolobulillares pequeñas y signos de disminución de volumen del mismo lóbulo. Superficies pleurales y pericardio sin alteraciones. Corazón de tamaño normal. Grandes vasos mediastínicos de trayecto y calibre normales. Placas ateromatosas en arco aórtico y aorta descendente. No se observa linfonodos mediastínicos aumentados de tamaño. Esqueleto torácico sin evidencias de lesiones traumáticas ni infiltrativas.
Impresión diagnóstica: Sin evidencias de tromboembolismo pulmonar. Foco de condensación persistente del lóbulo inferior izquierdo, que pudiera ser de origen neoplásico. Se sugiere estudio histológico. Ateromatosis aórtica.